Tomografía computada de tórax

Hallazgos:
Se logra adecuado contraste a nivel de arteria pulmonar y ramas segmentarias. Defecto de llene central en relación a la rama interlobar derecha extendiendose hacia ramas segmentarias basales del lobulo inferior . Defectos de llene en ramas segmentarias de ambos lobulos superiores y lóbulo inferior izquierdo. Condensaciones en ambos lobulos inferiores. La condensación del lobulo inferior derecho presenta una extensa área que no se enriquece con el medio de contraste. . El diámetro máximo del tronco de la arteria pulmonar es de 32 mm y la relación ventrículo derecho - ventrículo izquierdo es menor a 1. Se identifica derrame pleural bilateral mayor a derecha. No hay signos de neumotórax. Gruesas calcificaciones en el plano de la válvula aórtica. Tubo de traqueostomía correctamente ubicado. Vía venosa central subclavia derecha con su extremo distal en aurícula derecha. Sonda enteral en el lumen esofágico, con su extremo distal no evaluable en estos cortes.

Impresión diagnóstica:
Tromboembolismo pulmonar bilateral, con características de agudo. Dilatacion del tronco de la arteria pulmoar,